Informe de TC de tórax
Antecedentes clínicos: Sepsis sin foco. Neoplasia próstata etapa IV.
Hallazgos: Vía aérea permeable. Bandas atelectásicas subsegmentarias de ambos lóbulos inferiores. Opacidades en vidrio esmerilado peribronquiales en el lóbulo medio. Engrosamiento septal leve de contorno de forma bien definido en el lóbulo inferior derecho. No se observan nódulos sospechosos. Derrame pleural marginal bilateral. Aorta y arteria pulmonar de calibre conservado. Corazón de tamaño normal. Linfonodos hiliares y mediastínicos levemente aumentados de tamaño, de hasta 13 mm. Adenopatías retrocrurales, de menor tamaño que en octubre de 2020. Acuñamiento cuerpo vertebral de L1. Esclerosis de la primera costilla derecha y del apéndice xifoides.
Impresión: Opacidades en vidrio esmerilado en el lóbulo medio inespecíficas, posiblemente inflamatorias. Mínimo derrame pleural bilateral y atelectasias basales bilaterales. Leve engrosamiento septal basal derecho que podría representar una infiltración linfática neoplásica. Adenopatías mediastínicas y retrocrurales. Esclerosis ósea de aspecto secundario.